TC DE TÓRAX
HALLAZGOS: Tráquea y vía aérea central permeables, de calibre normal. Pulmones de volumen normal, tenues opacidades en vidrio esmerilado en la periferia de la língula y los segmentos basales de ambos lóbulos inferiores, hacia lateral, probablemente de origen inflamatorio. No se demostró masas o nódulos pulmonares sospechosos de lesión maligna. En el mediastino el corazón y los grandes vasos son de calibre normal, hay abundante calcificación de la aorta y las coronarias. Arteria pulmonar de calibre normal. No se demostró masas mediastínicas ni tampoco adenopatías.
IMPRESIÓN: Ateromatosis aorto coronaria. Tenues focos de aspecto inflamatorio pulmonares en distribución descrita.